Descripción de hallazgos:
Árbol tráqueo-bronquial principal permeable. Extenso enfisema panacinar de predominio en lóbulos superiores y medio y segmentos superiores de los lóbulos inferiores. En lóbulos inferiores predomina el enfisema centrolobulillar con algunas áreas quísticas periféricas de predominio a derecha, de aspecto fibroso. En segmento basal posterior izquierdo se observa lesión redondeada de 33 x 27 mm, con densidad grasa y de partes blandas, además de pequeñas calcificaciones puntiformes en su interior. No se observa derrame pleural. Grandes vasos mediastínicos de trayecto y calibre normal. Corazón de tamaño normal. Se observan numerosos linfonodos mediastínico, todos menores de 1 cm.

Impresión:
Extenso enfisema pulmonar. Nódulo pulmonar izquierdo compatible con hamartoma.